TOMOGRAFÍA COMPUTADA DE TÓRAX

DESCRIPCIÓN DE HALLAZGOS:
Tráquea y bronquios principales permeables. Han aparecido algunos focos de condensación y vidrio esmerilado bilaterales en las regiones medias y superiores. Derrame pleural bilateral de mayor cuantía que en estudio previo, sin signos de tabicación o engrosamiento pleural, con atelectasia pasiva del pulmón adyacente. Pequeños nódulos pulmonares derechos sin cambios. Grandes vasos mediastínicos de trayecto y calibre conservados. El tronco de la arteria pulmonar mide 25mm. Artefactos de movimiento en los lóbulos inferiores que limitan la evaluación de la circulación pulmonar. Corazón de tamaño normal. Leve cantidad de líquido pericárdico Ateromatosis cálcica de arco aórtico y escasas calcificaciones en arteria coronaria derecha. Stent en la arteria circunfleja. Cambios quirúrgicos en el mediastino. Se han retirado los tubos de drenaje. No se observan colecciones o gas en el mediastino. No se observa linfonodos mediastínicos o hiliares aumentados de tamaño. Suturas metálicas esternales, no se ven alineadas, sin signos de dehiscencia. Esqueleto óseo torácico sin lesiones de aspecto traumático ni infiltrativas. Líquido libre perihepático.

IMPRESIÓN:
Focos de relleno alveolar bilaterales que puede estar en contexto de un compromiso infeccioso. Derrame pleural bilateral leve a moderado, de mayor cuantía que en estudio previo. Líquido libre perihepático.